TOMOGRAFÍA COMPUTADA DE TÓRAX

HALLAZGOS:
Árbol tráqueo-bronquial principal permeable. Grandes vasos mediastínicos de trayecto y calibre normal. Pulmones bien insuflados, sin imágenes de condensación. No hay nódulos mayores de 3 mm. No se observa derrame pleural. No se observa linfonodos mediastínicos aumentados de tamaño. Corazón de tamaño normal. Nodulos tirodeos derechos menores de 10 mm. Pequeña hernia de Bochdalek izquierda con contenido adiposo

IMPRESIÓN DIAGNÓSTICA:
Nódulos tiroideos como hallazgo incidental. Hernia de Bochdalek izquierda pequeña.